Tomografía computada de tórax
Descripción de hallazgos: Examen técnicamente adecuado, con buena opacificación de la arteria pulmonar y sus ramas. No se observan defectos de llene en el árbol arterial pulmonar compatibles con trombos. Tronco de la arteria pulmonar de 35 mm de diámetro. Cardiomegalia con relación VD/VI < 1. Pericardio sin alteraciones. Calcificaciones coronarias. Grandes vasos mediastínicos de trayecto conservado. Ateromatosis mixta aórtica. No se observan linfonodos mediastínicos aumentados de tamaño. Superficies pleurales sin alteraciones. Árbol traqueo-bronquial principal permeable. Pulmones sin imágenes de condensación ni nódulos sospechosos. Bandas atelectásicas bibasales. Esqueleto torácico sin lesiones. Marcapasos en región pectoral izquierda con electrodos continuos en aurícula y ventrículo derechos.
Impresión diagnóstica: Examen sin evidencias de tromboembolismo pulmonar. Signos de hipertensión pulmonar. Cardiomegalia. Ateromatosis aórtica y coronaria.